TC DE TÓRAX

ANTECEDENTES CLÍNICOS:
Cáncer colorrectal avanzado. Se cuenta con exámenes previos, último de octubre de 2018.

DESCRIPCIÓN DE HALLAZGOS:
Vía aérea principal permeable. No se observa condensaciones. Los nódulos pulmonares que se controlan han aumentado significativamente de número y tamaño, en los lóbulos inferiores la mayoría están cavitados, los mayores en el segmento basal posterior del lóbulo inferior derecho, confluyendo en una masa de 39 mm (previo 22 mm). No se observa derrame pleural. Grandes vasos mediastínicos permeables y de calibre normal. Corazón de tamaño conservado. No se observa derrame pericárdico. Reservorio de quimioterapia subcutáneo pectoral derecho, con extremo de catéter en aurícula derecha. Disminución de tamaño de los linfonodos mediastínicos descritos previamente, ninguno mayor de 10 mm en el eje menor. No se observa lesiones óseas.

IMPRESIÓN:
Aumento significativo en tamaño y número de los nódulos pulmonares bilaterales.